Tomografía computada de tórax

Hallazgos:
Árbol traqueo-bronquial principal permeable. No se observan imágenes de condensación. Engrosamiento de las paredes bronquiales asociado a nódulos centrolobulillares agrupados con morfología de árbol en brote en el segmento basal posterior derecho. Nódulo subpleural de 6 mm en el mismo segmento. Superficies pleurales y pericardio sin alteraciones. Corazón de tamaño normal. Grandes vasos mediastínicos de trayecto y calibre normales. El tronco de la arteria pulmonar mide 23 mm. No se observan linfonodos mediastínicos aumentados de tamaño. Adenopatías axilares bilaterales, de hasta 19 mm. Esqueleto torácico sin lesiones traumáticas ni infiltrativas evidentes.

Impresión:
Signos de bronquiolitis infecciosa en el segmento basal posterior derecho. Nódulo subpleural en LID, de naturaleza indeterminada. Adenopatías axilares bilaterales.